INFORME DE TC DE TÓRAX
ANTECEDENTES CLÍNICOS: Baja de peso en estudio. Obs mesotelioma.
HALLAZGOS: Tráquea y bronquios permeables. Engrosamiento bronquial basal bilateral, con secreciones a impactación mucosa en el lóbulo inferior izquierdo. No se observan focos de condensación ni nódulos sospechosos de una enfermedad neoplásica. Gruesa placa pleural anterolateral derecha calcificada y placa calcificada posterior adyacente al nacimiento de las costillas, de menor tamaño. No se observan engrosamientos pleurales sospechosos de enfermedad neoplásica. No se observa derrame pleural. Aorta torácica y arteria pulmonar de calibre conservado. Placas de ateroma en la pared aórtica y arterias coronarias. Corazón de tamaño normal. No se observan adenopatías hiliares o mediastínicas. Linfonodos cervicales inferiores y axilares normales. Estructura ósea sin lesiones destructivas o infiltrativas.
IMPRESIÓN: Signos inflamatorios bronquiales de predominio basal izquierdo. Placas pleurales derechas calcificadas. Aterosclerosis aórtica y coronaria.